TC DE TÓRAX
HALLAZGOS: Tráquea y bronquios principales permeables. Nodulo calcificado de 3 mm en el lobulo inferior izquierdo. Áreas de enfisema paraseptal y centro lobulillar aisladas en ambos pulmones. Aorta y grandes vasos mediastínicos de calibre normal. No se observa linfonodos mediastínicos mayores de 10 mm de diámetro. Corazón de tamaño normal. No se observa derrame pericárdico. No se observa derrame pleural.
IMPRESIÓN: No se observa imágenes sugerentes de sarcoidosis. Escasas imágenes de enfisema centro lobulillar